INFORME DE TC DE TÓRAX

HALLAZGOS:
Árbol traqueo-bronquial principal permeable, con algunas secreciones traqueales. Disminución de volumen del lóbulo inferior derecho secundario a ascenso diafragmático derecho. Enfisema centrolobulillar y algunos quistes pulmonares predominantes en los segmentos posteriores de ambos lóbulos superiores, asociados a tenues opacidades en vidrio esmerilado a ese nivel, reticulo intralobulillar y escasas bronquiolectasias por tracción. Opacidad en banda subsegmentaria anterior del lóbulo medio de aspecto residual. Dos nódulos sólidos de hasta 4 mm en el segmento anterior del LSD, uno de ellos en situación subpleural, de aspecto indeterminado. Nódulo sólido de 5 mm en el segmento anterior del LSI, indeterminado. No se observan linfonodos mediastínicos aumentados de tamaño. Corazón de tamaño normal. Pericardio sin alteraciones. Grandes vasos mediastínicos de trayecto y calibre normal. Calcificaciones parietales de aorta y sus ramas braquiocefálica y coronarias. No se observa derrame pleural. Cambios degenerativos de la columna dorsal. Lesiones focales hepáticas hipodensas de hasta 33 mm. Cuerpo extraño metálico en lumen de colon transverso.

IMPRESIÓN:
Enfisema asociado a escasas imágenes de fibrosis. Ascenso de la cúpula diafragmática derecha posiblemente secundaria a parálisis frénica Nódulos pulmonares indeterminados en LSD y LSI. Ateromatosis calcificada aortocoronaria. Lesiones focales hepáticas de naturaleza indeterminada, muy probablemente quísticas.